HALLAZGOS: Tráquea y bronquios principales permeables. No se observan focos de condensación pulmonar. Persisten de similar tamaño los nódulos pulmonares calcificados del segmento anterior del lóbulo superior izquierdo, benignos. No han aparecido nódulos pulmonares sospechosos. Las opacidades intersticiales basales derechas visibles previamente se han resuelto. Pleura y pericardio sin alteraciones. Corazón de tamaño normal. Grandes vasos mediastínicos y trayecto y calibre normales. Reservorio de quimioterapia a derecha, con extremo distal en cava superior. No se observa linfonodos mediastínicos ni hiliares aumentados de tamaño. Esqueleto torácico sin evidencia de lesiones traumáticas ni de aspecto agresivo. Reservorio de quimioterapia en partes blandas del hemitórax derecho, con extremo de catéter en vena cava superior.
IMPRESIÓN: Sin evidencias de diseminación torácica de primario conocido.